Tomografía computada de tórax
Hallazgos: Tráquea y bronquios principales permeables, con algunas secreciones. Engrosamiento bronquial difuso y algunas bronquiectasias cilíndricas en lóbulo medio, língula y, en menor medida, en el lóbulo superior derecho. Opacidades nodulares centrolobulillares que adoptan la configuración de "árbol en brote" y que comprometen lóbulo medio, língula y segmentos basales anterior del lóbulo inferior derecho, basal anteromedial y basal lateral del lóbulo inferior izquierdo, asociadas a pequeños focos de condensación periféricos en los mismos segmentos. Pequeñas áreas de engrosamiento pleural en lóbulos superiores. No se observa derrame pleural. Algunos nódulos calcificados benignos. No se observa nódulos sospechosos. Pericardio sin alteraciones. Corazón de tamaño normal. Grandes vasos mediastínicos de trayecto y calibre conservados. Placas ateromatosas calcificadas en arco aórtico y arteria subclavia derecha. Algunas linfoadenopatías mediastínicas, la de mayor tamaño paratraqueal inferior izquierda de 12 mm. No se observa lesiones óseas de aspecto agresivo en el esqueleto torácico.
Impresión diagnóstica: Opacidades centrolobulillares y pequeños focos de condensación bilaterales, de predominio en língula y lóbulo medio, de aspecto inflamatorio - infeccioso. Entre los diagnósticos diferenciales considerar M.A.C. Bronquiectasias bilaterales. Pequeñas adenopatías mediastínicas. Ateromatosis aórtica.